Tomografía computada de tórax
Descripción de hallazgos: Adecuada opacificación de la arteria pulmonar y de sus ramas principales. Pequeño defecto de llene lineal que se extiende desde la rama principal derecha hacia la rama para el LSD, compatible con trombo residual. Repermeabilización del trombo de la rama interlobar. No se observan otros defectos de llene en el resto del árbol arterial pulmonar. Cámaras cardíacas de tamaño conservado, con adecuada relación, sin signos de sobrecarga derecha. No se observa derrame pericárdico. Tronco de arteria pulmonar de calibre normal, mide 25 mm. Persiste el trombo arterial adherido a la pared del arco aórtico distal y la pequeña calcificación parietal adyacente, se extiende hasta la aorta descendente proximal; el borde libre del trombo hacia el lumen está menos definido. Se mantiene el catéter venoso central subclavio derecho, con extremo distal en aurícula derecha. Árbol tráqueo-bronquial principal permeable. Ha aumentado de tamaño la condensación/atelectasia del lóbulo inferior izquierdo, extendiéndose hasta el segmento superior. Se mantiene el foco de condensación de la língula. Se han resuelto las opacidades nodulares de los lóbulos superiores y língula. Se mantienen las bandas atelectásicas de lóbulos inferior derecho y medio. Discreto aumento del derrame pleural izquierdo, de leve cuantía. Derrame pleural laminar derecho. No se observan adenopatías mediastínicas. Pequeñas adenopatías cervicales inferiores izquierdas de hasta 12 mm. Esqueleto torácico sin lesiones de aspecto agresivo. Costilla cervical izquierda, como variante anatómica.
Impresión diagnóstica: Tromboembolismo pulmonar residual de APD y rama para el LSD, sin signos de sobrecarga del VD. No se observa nuevo TEP. Trombo luminal del arco aórtico, sin cambios significativos. Foco de condensación de la língula sin cambios. Condensación/atelectasia del lóbulo inferior izquierdo, de mayor volumen que en estudio previo. Leve derrame pleural izquierdo, de leve mayor cuantía.